Hallazgos: Se obtuvo una adecuada opacificación del territorio arterial pulmonar mediante la inyección de contraste endovenoso, hay moderado artefacto de movimiento respiratorio. El tronco y las ramas de la arteria pulmonar se aprecian permeables hasta el nivel segmentario, no observando defectos de llene que sugieran la presencia de trombo. En ambos campos pulmonares se advierte extensas áreas de relleno alveolar, de distribución central y predominio de los lóbulos superiores. Gruesas bandas atelectásicas en ambos lóbulos inferiores. Arbol traqueo bronquial principal permeable. Derrame pleural bilateral de leve a moderada cuantía mayor a derecha, no observo signos de encapsulamiento. No se observa adenopatías ni colecciones mediastínicas. Corazón de tamaño normal, válvula protésica en posición mitral, alambre de electrodo de estimulación epicárdico con un corto trayecto cavitario en el VD. Leve a moderado derrame pericárdico con una densidad aproximada a 22 UH, y un espesor de hasta 18 mm. Aorta torácica de calibre normal. Cerclaje de alambre esternal. No observo neumotórax.
Impresión diagnóstica: Sin evidencia de trombo-embolismo pulmonar actual. Los hallazgos a nivel del parénquima pulmonar son concordantes con diagnóstico de referencia de edema pulmonar, en el diagnóstico diferencial se incluye la hemorragia alveolar y neumonía multifocal. Leve a moderado derrame pleural bilateral. Moderado derrame pericárdico.